Hallazgos: Vía aérea principal permeable. Engrosamiento de las paredes bronquiales. Escasas imágenes de enfisema paraseptal. No se observan imágenes de condensación. Aumento de densidad en vidrio esmerilado bilateral que se distribuye en las regiones medias e inferiores. No se observa panalización. No se observa derrame pleural ni neumotórax. Grandes vasos mediastínicos de trayecto y calibre normales. Corazón de tamaño normal. No se observa linfonodos mediastínicos hiliares mayores de 10 mm.
Impresión: Enfisema pulmonar. Opacidades en vidrio esmerilado bilateral que sugiere una enfermedad intersticial asociada al tabaco (DIP). Se sugiere controlar.